Tomografía computada de tórax

Antecedentes:
Neutropenia febril. Absceso del músculo deltoides izquierdo.

Hallazgos:
Vía aérea permeable. No se observan focos de condensación o nódulos mayores de 5 mm. Pleura normal. Aorta de trayecto y calibre conservado. Arteria pulmonar de calibre normal. Corazón de tamaño en Linfonodos hiliares y mediastínicos de tamaño normal. Colección de 43 x 18 mm en el espesor del músculo deltoides izquierdo. No se observa derrame en la articulación glenohumeral. Estructura ósea sin lesiones destructivas.

Impresión:
Absceso del músculo deltoides izquierdo.